INFORME DE TC DE TÓRAX
HALLAZGOS: Árbol traqueo-bronquial principal permeable. Leve engrosamiento bronquial. No identifico focos de condensación ni nódulos. Patrón de retículo periférico y escaso vidrio esmerilado, que ha permanecido estable en comparación con estudio previo. Leve enfisema pulmonar. Superficies pleurales y pericardio sin alteraciones. Corazón de tamaño normal. Grandes vasos mediastínicos de calibre y trayecto conservados. No se identifican linfonodos mediastínicos aumentados de tamaño. Esqueleto torácico sin lesiones óseas destructivas ni traumáticas. Espondilosis dorsal multisegmentaria. Foco de enostosis en el cuerpo vertebral de T12.
IMPRESIÓN: Estudio sin evidencias de diseminación torácica de primario conocido. Enfisema asociado a alteración pulmonar intersticial de limitada extensión, sin cambios.